Tomografía computada de tórax
Hallazgos: Tráquea y bronquios permeables, de calibre normal. Enfisema pulmonar centro-lobulillar y paraseptal mayor en los lóbulos superiores. En la periferia del lóbulo superior derecho, segmento apical se observa un nódulo de 2.7 x 2.1 x 2.4 cm. en los ejes coronal, axial y sagital respectivamente, medido en ventana mediastínica. En el segmento superior del lóbulo inferior izquierdo se observa una masa de 5.5 x 5.5 x 5.3 cm. en los mismos ejes, que alcanza hasta la región hiliar disminuyendo de calibre el bronquio para el lóbulo inferior. El bronquio para el segmento superior se encuentra obliterado. La masa contacta con el bronquio en el lóbulo superior sin comprometerla. También compromete invade la arteria para el lóbulo inferior izquierdo. Venas pulmonares de calibre normal. Imagen de partes blandas que compromete la región hiliar izquierda con aspecto de un conglomerado de adenopatías. Adenopatías mediastínicas paratraqueales bilaterales, paraaorticas, prevasculares y subcarinal, esta última de 3.9 cm. de diámetro mayor. Grandes vasos de trayecto y calibre normal. Ateromatosis aórtica. Corazón de tamaño normal. Pericardio sin alteraciones. No se observa derrame pericárdico ni pleural. Glándulas suprarrenales normales.
Impresión diagnóstica: Masa pulmonar izquierda en el segmento superior del lóbulo inferior de aspecto neoplásico con compromiso bronquial y vascular para el lóbulo inferior. Nódulo en el lóbulo superior derecho de aspecto neoplásico que puede corresponder a una lesión secundaria o sincrónica. Adenopatías hiliares y mediastínicas bilaterales. Enfisema pulmonar. Arterioesclerosis aórtica.